Informe de TC de tórax
Antecedentes: Control post perforación esofágica, se compara con tomografía del 13 de octubre de 2017.
Hallazgos: Vía aérea principal permeable, con secreciones en el lumen de la tráquea y bronquio fuente derecho. Ha aumentado el derrame pleural derecho, que presenta algunos contornos convexos en el lóbulo superior y marcado realce de las hojas pleurales, además de algunas burbuja de gas en su espesor en el lóbulo inferior. Persiste derrame pleural izquierdo moderado, sin signos de organización ni realce pleural, con densidad de agua. Neumotórax laminar izquierdo, se ha resuelto el neumotórax derecho. Rodeando el esófago distal se observa varias colecciones mal delimitadas y leve cantidad de líquido en el mediastino. Estas colecciones impresionan comunicadas con el espacio pleural derecho. Se observa dos tubos de drenaje que ingresan por el abdomen hacia el mediastino, uno ubicado en la región paraesofágica izquierda, adyacente al hilio pulmonar y otro con extremo distal en el espacio pleural derecho posteromedial. No se observa derrame pericárdico. Adenopatías mediastínicas de discreto mayor tamaño. Tubo pleural derecho con extremo distal en la región apical, en contacto con el parénquima pulmonar. No han aparecido condensaciones. Atelectasia de gran parte del lóbulo inferior derecho y parcial del lóbulo inferior izquierdo. Se ha retirado el tubo de drenaje mediastínico anterior. Endoprótesis esofágica sin cambios de posición, con contenido endoluminal de retención. Resto sin cambios significativos.
Impresión: Colecciones mediastínicas paraesofágicas inferiores. Derrame pleural derecho moderado con características de exudado, loculado y aparentemente comunicado con las colecciones mediastínicas. Derrame pleural izquierdo moderado no complicado. Adenopatías mediastínicas. Neumotórax laminar izquierdo y resolución del neumotórax derecho.